TC de tórax

Hallazgos:
Árbol tráqueo bronquial principal permeable. Engrosamiento de las paredes bronquiales en ambos lóbulos inferiores. Condensación de forma triangular en el segmento inferior de la língula que impresiona de origen atelectásico. Atelectasias subsegmentarias bibasales. Nódulo sólido a nivel del segmento posterior del lóbulo superior derecho de 6 mm. Enfisema centro lobulillar leve de predominio en lóbulos superiores. Superficies pleurales y pericardio sin alteraciones. Corazón de tamaño normal. Grandes vasos mediastínicos de trayecto y calibre normales. No se observa linfonodos mediastínicos aumentados de tamaño. Esqueleto torácico sin lesiones de aspecto traumático ni destructivo.

Impresión:
Leve enfisema asociado a cambios inflamatorios de la vía aérea. Nódulo pulmonar sólido de naturaleza indeterminada, se sugiere controlar.